Informe de TC de tórax

Descripción de hallazgos:
Árbol traqueo-bronquial principal permeable, con algunas secreciones mucosas. No se observa focos de condensación ni nódulos de carácter sospechoso. Superficies pleurales y pericardio sin alteraciones. Corazón de tamaño normal. Grandes vasos mediastínicos de calibre y trayecto normales. Placas de ateromas en la aorta descendente. No se identifica linfonodos mediastínicos aumentados de tamaño. Esqueleto torácico sin lesiones traumáticas ni infiltrativas evidentes. Cambios degenerativos en la columna dorsal. Hernia diafragmática posterior derecha, con contenido adiposo, sin signos de complicación. Lesión focal hepática hipodensa, de 8 mm, en el segmento III. Quiste renal izquierdo de aspecto simple, de 17 mm de diámetro.

Impresión diagnóstica:
Ateromatosis aórtica.